TC de tórax

Descripción de hallazgos:
Árbol traqueo-bronquial principal permeable. Pulmones adecuadamente insuflados, sin imágenes de condensación ni nódulos sospechosos. Leves cambios cicatriciales apicales bilaterales visibles en estudio previo. Superficies pleurales y pericardio sin alteraciones. Corazón de tamaño normal. Grandes vasos mediastínicos de trayecto y calibre normales. Mínima ateromatosis calcificada en la aorta descendente. No se observan linfonodos mediastínicos aumentados de tamaño. Linfonodo paracardíaco de 5 mm, sin cambios. Esqueleto torácico sin lesiones traumáticas ni infiltrativas evidentes.

Impresión:
Sin signos de diseminación de su enfermedad en el tórax.